TOMOGRAFÍA COMPUTADA DE TÓRAX

ANTECEDENTES:
Control de hemangiopericitoma operado. Se compara con tomografía del 28 diciembre de 1018.

HALLAZGOS:
Cambios quirúrgicos en el lóbulo inferior derecho sin cambios. Nódulos pulmonares bilaterales sin cambios significativos, el mayor de ellos en el lóbulo superior izquierdo, de 21 mm en este control. Se han resuelto algunas opacidades en vidrio esmerilado adyacentes. Ascenso del hemidiafragma derecho. Mínima cantidad de líquido pleural derecho. Corazón y grandes vasos sin variaciones. Leve dilatación del esófago con pared de grosor normal. Bocio nodular. Estructura ósea sin lesiones destructivas o infiltrativas. Imagen de esclerosis ósea en cuerpo vertebral dorsal inferior, sin cambios en los controles. Fractura condrocostal derecha antigua.

IMPRESIÓN DIAGNÓSTICA:
Nódulos pulmonares sin variaciones significativas. Cambios quirúrgicos en el hemitórax derecho.